HALLAZGOS: Árbol tráqueo-bronquial principal permeable. Algunos signos impactación mucosa en el segmento apicoposterior del lóbulo superior izquierdo. Significativa disminución de las condensaciones en la língula y en el segmento superior del lóbulo inferior izquierdo, persistiendo leve retracción pleural. Ha aparecido un nódulo sólido de 7 mm en el segmento superior del lóbulo inferior derecho (imagen 125) con algunas imágenes de impactación mucosa de vía aérea adyacente. Nódulos sólidos en el lóbulo superior derecho de ubicación paracisural (imagen 173) y en el segmento posterior, adyacente al bronquio fuente ipsilateral de 8 mm (imagen 126), ambos de leve menor tamaño que en estudio previo (antes medían 6 y 9 mm respectivamente). Resto de los nódulos campos pulmonares sin cambios significativos. No se aprecia derrame pleural. Pericardio sin alteraciones. Grandes vasos mediastínicos de trayecto y calibre normal. Persiste leve dilatación de una arteria bronquial de la aorta descendente, hacia el hilio izquierdo. Corazón de tamaño normal. Adenopatía subcarinal que ha disminuido de tamaño de 6 a 13 mm. No se observan lesiones destructivas en tres todo torácico. Algunos cambios degenerativos de columna dorsal.
IMPRESIÓN: Regresión casi completa de los focos de condensación del lóbulo inferior izquierdo y língula. Aparición de un nódulo en el segmento superior del lóbulo inferior derecho posiblemente de naturaleza inflamatoria. Disminución de tamaño de los nódulos del lóbulo superior derecho descritos y de la adenopatía subcarinal.